TC de tórax

Descripción de hallazgos:
Tráquea y bronquios principales permeables, de calibre normal. La pared de la tráquea se observa levemente engrosada. Parénquima pulmonar de estructura alterada, con imágenes de enfisema paraseptal de predominio en segmentos apicales de ambos lóbulos superiores. En comparación a examen previo se mantiene pequeña opacidad periférica mixta de 11 mm en el segmento superior del lóbulo inferior izquierdo y con broncograma aéreo. Al igual que en el examen anterior se observa nódulo calcificado de 2 mm en el segmento apical del lóbulo superior izquierdo, nódulos menores de 2 mm en el segmento apical del lóbulo superior derecho y uno de 3 mm en el segmento lateral del lóbulo medio. La opacidad nodular de 5 mm en el segmento anterior del lóbulo superior izquierdo ha disminuido de tamaño. No se observa derrame pleural. Grandes vasos de trayecto normal. La aorta ascendente mide 34 mm y la descendente 26 mm. Pequeñas calcificaciones en la pared de la aorta. Tronco de la arteria pulmonar mide 24 mm. Corazón de tamaño normal. No se observa linfonodos mediastínicos aumentados de tamaño.

Impresión:
Enfisema paraseptal de predominio en lóbulos superiores. Pequeños nódulos pulmonares de naturaleza indeterminada sin cambios respecto a examen previo. Nódulo mixto persistente del segmento superior del lóbulo inferior izquierdo, sospechoso de malignidad. Ateromatosis aórtica.